TC de tórax
Descripción de hallazgos: Vía aérea principal permeable. Menor compromiso del parénquima pulmonar, con disminución del número y extensión de los focos de vidrio esmerilado en todos los lóbulos, actualmente predominan en ambos lóbulos inferiores. Persisten pequeños focos de relleno alveolar en la periferia del segmento superior lingular y en la periferia de segmentos basales del lóbulo inferior izquierdo. No se identifica derrame pleural. Grandes vasos mediastínicos de trayecto y calibre normal. Catéter venoso central de inserción periférica subclavio derecho con extremo distal insinuado en la aurícula derecha. Corazón de tamaño normal, no se observa derrame pericárdico. Adenopatías paratraqueales inferiores, hiliares derechas y axilares sin variaciones significativas. No se observa lesiones óseas de aspecto agresivo evidentes. Leve acuñamiento anterior del cuerpo vertebral de L1.
Impresión: Disminución de la extensión y densidad de las opacidades pulmonares bilaterales. El resto del estudio sin nuevos hallazgos.